Tomografía computada de tórax
Descripción de hallazgos: Se logra adecuado contraste a nivel de arteria pulmonar y ramas segmentarias. No se observan defectos de llene en el árbol arterial pulmonar compatibles con trombos Tronco de la arteria pulmonar de 25 mm de diámetro. Cámaras cardiacas de tamaño conservado, con relación VD/VI < 1. Aorta torácica de calibre normal, sin signos de disección, hematoma intramural o úlcera penetrante. No se observan linfonodos mediastínicos aumentados de tamaño. Superficies pleurales y pericardio sin alteraciones. Árbol traqueo-bronquial principal permeable. Pulmones adecuadamente insuflados, sin imágenes de condensación ni nódulos sólidos mayores a 3mm Esqueleto torácico sin lesiones.
Impresión: Examen negativo para tromboembolismo pulmonar.